Tomografía computada de tórax

Hallazgos:
Árbol traqueo-bronquial principal permeable. Pulmones adecuadamente insuflados Se identifican múltiples nódulos sólidos pulmonares bilaterales, siendo el de mayor tamaño un nódulo peribronquial ubicado en el LID, el cual mide 19 mm. en su diámetro transverso e impronta, sin condicionar una estenosis significativa, el aspecto posterior del bronquio para el segmento anterior del LID Superficies pleurales y pericardio sin alteraciones. Corazón de tamaño normal. Grandes vasos mediastínicos de trayecto y calibre normales. El tronco de la arteria pulmonar mide 28 mm aproximadamente. Masa sólida, mal definida en este estudio no contrastado, la cual mide aproximadamente 33 mm, de ubicación cervical inferior derecha. Esqueleto torácico sin lesiones.

Impresión diagnóstica:
Múltiples nódulos pulmonares, sugerentes de implantes segundarios Masa mal definida en región cervical inferior derecha, que puede corresponder a adenopatías, se sugiere estudio contrastado para mejor caracterización.